Tomografía computada de tórax
Descripción de hallazgos: Vía aérea principal permeable, con algunas secreciones traqueales. Los extensos focos de condensación cavitados de los lóbulos superiores y lóbulo medio no muestran variaciones significativas en tamaño ni extensión, sólo una mínima disminución de tamaño de la cavidad apicoposterior izquierda. Ha aumentado el vidrio esmerilado bilateral perihiliar. También persisten los nódulos centrolobulillares bilaterales. Leve enfisema pulmonar paraseptal. Algunas imágenes nodulares pequeñas, pueden corresponder a neumatoceles, también sin cambios. No se observa derrame pleural ni neumotórax. Grandes vasos del mediastino permeables. Escasas placas de ateroma parietales aórticas. Corazón de tamaño normal. Calcificaciones coronarias. No se observa derrame pericárdico. No se identifica adenopatías. Esqueleto torácico sin lesiones traumáticas o infiltrativas.
Impresión: Aumento del vidrio esmerilado bilateral. Resto del estudio sin cambios significativos.